Hallazgos:
Vía aérea principal permeable. No se observa focos de condensación ni nódulos sospechosos. Contornos pleurales y pericárdico conservados. Corazón de tamaño normal. No se observan derrame pericárdico. Grandes vasos mediastínicos de calibre y trayecto conservado. Linfonodo paracardíaco derecho de 5 mm y paratraqueal inferior derecho de 11 mm, sin cambios significativos. Esqueleto torácico sin lesiones agresivas ni traumaticas . Material de osteosíntesis en el extremo proximal humeral derecho. Hemangioma en el cuerpo vertebral de T8 sin cambios. Reservorio de quimioterapia con catéter con su extremo distal en unión cavo atrial. Pequeña hernia hiatal por deslizamiento.

Impresión:
Estudio sin cambios significativos.